Descripción de hallazgos: Vía aérea principal permeable. No se observa focos de condensación ni nódulos pulmonares sospechosos. Superficie pleural sin alteraciones. Grandes vasos mediastínicos permeables y de calibre conservado. Arteria subclavia derecha aberrante, variante anatómica. Corazón de tamaño normal, pericardio sin lesiones. No se identifica adenopatías hiliares o mediastínicas. Persiste la lesión nodular hipovascular paravertebral izquierda de similar tamaño y relaciones con estructuras adyacentes. Tiroides aumentada de tamaño, con un nódulo hipodenso tiroideo izquierdo de 9 mm. Esqueleto torácico sin lesiones de aspecto agresivo. Espondilosis dorsal Reservorio de quimioterapia pectoral derecho con extremo distal del catéter en vena cava superior. Pequeña hernia hiatal por deslizamiento. En la mama derecha se observa un área de contorno nodular de aproximadamente 31 mm, que puede corresponder a nódulo o a tejido glandular agrupado.
Impresión: Lesión mediastínica posterior izquierda de probable origen neurogénico, sin cambios. Bocio y nódulo tiroideo izquierdo. Hernia hiatal. Área nodular mamaria derecha, que sugiere valorar en forma dirigida.